Tomografía computada de tórax

Descripción de hallazgos:
Árbol traqueo-bronquial principal permeable, con engrosamiento de las paredes bronquiales en forma difusa. Moderado a severo enfisema centrolobulillar y paraseptal, mayor en lóbulos superiores, de mayor magnitud respecto a estudios previos. Focos de relleno alveolar, peribronquiales, los de mayor tamaño en segmento posterior del LSD, segmentos superiores y basales posteriores de ambos lobulos inferiores, asociado a densidades centrolobulillares en arbol en brote. Superficies pleurales y pericardio sin alteraciones. Corazón de tamaño normal. Dilatación del tronco de la arteria pulmonar, mide 32 mm, sin cambios respecto a exámenes previos. Restantes grandes vasos mediastínicos de trayecto y calibre normales. No se observan linfonodos mediastínicos aumentados de tamaño. Fracturas antiguas del 7° al 9° arcos costales posteriores derechos. Incidentalmente, se observa sobredistensión vesicular, mide 64 mm de eje transverso y signos de nefropatía crónica a izquierda.

Impresión:
Múltiples focos de relleno alveolar bilaterales, compatible con focos neumonicos. Enfisema pulmonar. Dilatación del tronco de la arteria pulmonar, sin cambios. Fracturas costales derechas. Sobredistensión vesicular, que se sugiere evaluar dirigidamente con ultrasonido. Signos de nefropatía crónica izquierda.